TC DE TÓRAX

HALLAZGOS:
Tubo endotraqueal con extremo distal en bronquio fuente derecho. Tráquea y bronquios principales algo aumentado de calibre con bronquiectasias bilaterales, mayores en lóbulos inferiores, persistiendo algunas de las imágenes de impactación mucosa, particularmente segmento basal posterior y superior de lóbulo inferior derecho. Persiste la condensación del segmento basal posterior del lóbulo inferior derecho y algunos nódulos centrolobulillares. Han aumentado las atelectasias en base pulmonar izquierda. Se han agregado focos de condensación nodular en la língula y han aparecido opacidades centrolobulillares con patrón en árbol en brote en ambos lóbulos superiores y lóbulo medio. Engrosamiento liso de los septos de aspecto congestivo en bases pulmonares. Ha disminuido el leve derrame pleural bilateral. Pericardio de sin alteraciones. Corazón de tamaño conservado. Aumento del diámetro del ventrículo derecho. Grandes vasos del mediastino permeables. Calcificaciones en aorta, vasos coronarios y supraaórticos. No se identifican linfonodos mediastínicos aumentado de tamaño. Resto sin nuevos hallazgos. Esqueleto torácico con fracturas múltiples bilaterales, algunas de aspecto reciente (2 a 7 bilaterales, segmentaria en la 3 a izquierda), otras con signos de consolidación (3 a 6 a derecha).

IMPRESIÓN:
Intubación monobronquial derecha (avisado a Urgencia) Persiste la imagen de condensación basal posterior derecha y han aparecido imágenes de condensación nodular lingular y patrón sugerente a bronquiolitis infecciosa. Aumento de las atelectasias en ambas bases pulmonares. Bronquiectasias bilaterales, persistiendo algunas imágenes de impactación mucosa en el lóbulo inferior derecho. Diminución del leve derrame pleural bilateral. Ateromatosis aorto-coronario y de vasos supra-aórticos. Aumento del diámetro del ventrículo derecho que puede corresponder a sobrecarga. Fracturas costales bilaterales.